Informe de TC de tórax
Descripción de hallazgos: Lobectomía superior izquierda, sin proliferación en torno al muñón. Resto del árbol traqueobronquial principal permeable. Leve dilatación bronquial cilíndricas basales derechas. Bandas atelectásicas basales izquierdas. No se observan imágenes de condensación. Nódulos pulmonares inespecíficos sin cambios (imagen 27 y 67). No han aparecido nódulos pulmonares sospechosos. Vidrio esmerilado periférico mal delimitado en el segmento lateral del LM. Pericardio sin alteraciones. No se observa derrame pleural. Grandes vasos mediastínicos de calibre y trayecto normales. No se observan linfonodos mediastínicos ni axilares aumentados de tamaño. Esqueleto torácico sin lesiones infiltrativas evidentes.
Impresión: Sin evidencias de recidiva ni diseminación torácica. Vidrio esmerilado en LM. Se sugiere controlar.